TC de tórax
Descripción de hallazgos: Via aérea traqueo-bronquial permeable, com algunas secreciones que se movilizan post tos. Pulmones sin imágenes de condensación, ni nódulos mayores a 4 mm. Imágenes en vidrio esmerilado de predominio periférico y basal posterior bilateral que persiste en prono. No se observa panalización. Superficies pleurales y pericárdicas sin lesiones. Corazón de tamaño normal. Grandes vasos mediastínicos de trayecto y calibre normales. El tronco de la arteria pulmonar mide 25 mm. y la aorta ascendente mide 32mm. No se observan linfonodos mediastínicos mayores a 10 mm. Esqueleto torácico sin alteraciones destructivas.
Impresión diagnóstica: Signos de enfermedad pulmonar intersticial inicial en relación a colagenopatía.